Informe de TC de tórax
Hallazgos: Árbol traqueo bronquial principal permeable. No se observa focos de condensación. Los nódulos pulmonares del LSD miden actualmente 4 mm (imagen 37) y 5 mm (imagen 66), sin cambios significativos respecto a estudio previo. En el segmento ápico-posterior del LSI persisten los 3 nódulos anteriormente descritos, de 7 mm (imagen 21), 7 y 8 mm (imagen 25), de bordes espiculados, sin variación significativa. No han aparecido nuevos nódulos. Las opacidades reticulares asociadas a broquielectasias por tracción del lóbulo inferior derecho y, en menor grado, del lóbulo inferior izquierdo, se mantienen sin cambios. No se observa panal. Corazón de tamaño normal. No se observa engrosamiento ni derrame pericárdico. Dilatación de la aorta ascendente, mide 40 mm, sin cambios. Resto de los grandes vasos mediastínicos de calibre conservado. Defectos de llene en ramas para los segmentos medial del lóbulo medio y basal anteromedial del lóbulo inferior izquierdo con extensión ramas subsegmentarias, compatibles con trombos, en este estudio no angiográfico. No se observa engrosamiento ni derrame pleural. No se observa linfonodos mediastínicos ni hiliares aumentados de tamaño. Engrosamiento del hemidiafragma izquierdo sin cambios. Esqueleto torácico sin evidencia de lesión ósea traumática ni destructiva. Pequeños nódulos hipodensos tiroideos derechos.
Impresión: Nódulos pulmonares bilaterales de naturaleza indeterminada, sin cambios significativos respecto a examen previo. Engrosamiento de diafragma izquierdo, sin variación. Tromboembolismo pulmonar segmentario en lóbulo medio y lóbulo inferior izquierdo. Dilatación de aorta ascendente.